TC de tórax

Hallazgos:
Tubo traqueal con su extremo a 5 cm de la carina. Sonda gástrica bien posicionada. Tráquea y vía aérea principal permeable. Focos de condensación parenquimatosa pulmonar con apiñamiento de estructuras broncovasculares segmentarios basales y subsegmentarios ápicoposterior y língular izquierdos, del lóbulo medio y segmentos basales posteriores derechos. Leve derrame pleural bilateral izquierdo. No se identifica derrame pleural a derecha. Neumotórax moderado izquierdo. No se observa neumotórax a derecha. Corazón de tamaño conservado. No se visualiza derrame pericárdico. Grandes vasos mediastínicos permeables, de calibre normal. No se observan adenopatías mediastínicas. Fractura conminuta del séptimo arco costal anterior izquierdo.

Impresión diagnóstica:
Moderado neumotórax izquierdo asociado a fractura de la séptima costilla izquierda. Atelectasias segmentarias y subsegmentarias bilaterales mayor a izquierda. Leve derrame pleural izquierdo.